TC de tórax
Hallazgos: Engrosamiento bronquial segmentario y subsegmentario bilateral con algunos tapones mucosos. Atelectasia cicatricial de gran parte del LSD con dilatación bronquial asociada. El compromiso cicatricial involucra también el segmento superior del LID y el segmento lateral del medio. En el espesor de la atelectasia se observa una gran calcificación redondeada de 4 cm de diámetro. En el pulmón también se observan cambios cicatriciales, pero de menor magnitud, con opacidades lineales gruesas en el segmento apicoposterior del LSI y segmento superior del LII, asociada a leve dilatación bronquial. Condensaciones peribroncovasculares subsegmentarias, en lóbulos inferiores y lóbulo superior izquierdo posiblemente también secuelares. Atelectasia parcial basal izquierda y bandas cicatriciales. Focos aislados de vidrio esmerilado en el pulmón izquierdo, posiblemente inflamatorios. Patrón de atenuación mosaico, con áreas hipodensas de menor vascularización. Nódulo de 5 mm en segmento basal posterior de lóbulo inferior derecho (imagen 80) Adenopatías paratraqueales superiores derechas y subcarinal de hasta 11 mm. Algunos linfonodos calcificados. Tronco de la arteria pulmonar dilatado (32 mm) con aumento de diámetro de las arterias interlobares. Resto de grandes vasos mediastínicos de calibre normal. Silueta cardíaca de tamaño normal. Bandas atelectásicas bibasales mayores a izquierda y del lóbulo medio. No se observan lesiones óseas torácicas traumáticas o destructivas.
Impresión: Secuelas de TBC. Atelectasias cicatriciales bilaterales de predominio superior, con una masa de aspecto fibroso apical derecha. Signos inflamatorios bronquiales y leve bronquial dilatación secuelar. Hallazgos compatibles con bronquiolitis obliterativa. Nódulos pulmonar derecho de naturaleza indeterminada. Signos sospechosos de hipertensión pulmonar.